INFORME DE TC DE TÓRAX
HALLAZGOS: Artefacto de movimiento respiratorio, lo que limita la adecuada evaluación hacia las bases pulmonares. Vía aérea principal permeable, con algunas secreciones traqueales. Pulmones con múltiples focos de vidrio esmerilado en los lóbulos superiores y medio, algunos redondeados, de distribución predominantemente periférica, junto a otros peribroncovasculares, asociado a engrosamiento septal bilateral. Atelectasias subsegmentarias bibasales. No se identifican nódulos sospechosos. Leve derrame pleural bilateral, mayor a derecha. Corazón de tamaño normal, sin derrame pericárdico. Grandes vasos mediastínicos de calibre normal. Ateromatosis aórtica y de vasos supraaórticos. No se aprecian linfonodos aumentados de tamaño. Esqueleto torácico sin lesiones traumáticas ni destructivas. Catéter venoso central derecho, con extremo distal en vena cava superior. Pequeña hernia hiatal. En el tercio superior del riñón derecho se observa lesión quística de 52 mm con calcificación central.
IMPRESIÓN: Neumonía multifocal con patrón altamente sugerente de COVID-19. Leve derrame pleural bilateral, mayor a derecha. Ateromatosis aórtica y de vasos supraaórticos. Pequeña hernia hiatal. Lesión quística renal derecha.